Hallazgos: Árbol traqueo-bronquial principal permeable. Masa ovalada posterior inferior derecha, mide 55 mm de diámetro máximo, la cual se asocia a condensación atelectásica del segmento adyacente y moderado derrame pleural tabicado con derrame cisural. Nódulo pulmonar en el lóbulo superior derecho, mide 8 mm (imagen 85). Quiste pulmonar inferior derecho, mide 19 mm. Leve enfisema centrolobulillar y paraseptal izquierdos. Múltiples zonas de engrosamiento pleural nodular parietal y mediastínico derecho, el mayor mide 19 mm de diámetro en la pleura mediastínica, que impresiona comprometer el pericardio. Leve derrame pleura izquierdo, con atelectasia pasiva subsegmentaria postero-inferior. Corazón de tamaño normal. Grandes vasos mediastínicos de trayecto y calibre normales. Aorta con placas de ateroma calcificado. Conglomerado de adenopatías hiliares derechas, la mayor mide 19 mm de diámetro, adenopatías paratraqueales derechas, de hasta 10 mm medidas en el eje menor y retrocrurales de hasta 6 mm. Acuñamiento anterior de cuerpo vertebral de T10 Nódulo suprarrenal derecho, mide 32 mm de diámetro.
Impresión: Masa pulmonar del lóbulo inferior derecho, asociada a condensación atelectásica de segmentos postero-inferiores, engrosamiento nodular de la pleura, pericardio y adenopatías mediastínicas ipsilaterales. Moderado derrame pleural derecho loculado. Leve derrame pleural izquierdo. Nódulo suprarrenal derecho, sugerente de compromiso secundario. Enfisema pulmonar.